Informe de TC de tórax

Hallazgos:
Árbol traqueo-bronquial principal permeable, con algunas secreciones e impactación mucosa en vía aérea periférica. Persisten las finas opacidades reticulares intralobulillares de distribución periférica y sin un claro gradiente ápico-basal, con algunas bronquiolectasias por tracción, similares a estudio previo. No se observa panalización. En el presente control se identifican opacidades en vidrio esmerilado parechadas, asociado a engrosamiento septal, con patrón en "crazy paving" en ambos lóbulos superiores, lóbulo medio y segmentos superiores de los lóbulos inferiores. Atelectasia del lóbulo inferior derecho. Nódulos sólidos periféricos bilaterales de hasta 5 mm, sin cambios respecto de examen previo. Grandes vasos mediastínicos de trayecto y calibre normales. Tenues placas de ateroma calcificadas aorticas y coronarias. Corazón de tamaño normal. No se observa linfonodos mediastínicos aumentado de tamaño. Linfonodos calcificado subcarinal e hiliar derecho. Finas calcificaciones pleurales basales derechas. No se observa derrame pleural. Esqueleto torácico sin lesiones traumáticas o infiltrativas. Quiste renal izquierdo de 29mm.

Impresión:
Enfermedad pulmonar difusa con fibrosis, con patrón de posible UIP, sin cambios significativos. Opacidades en vidrio esmerilado con patrón crazy paving según lo descrito, que plantean la posibilidad de una etiología infecciosa. Resto sin cambios significativos.